TOMOGRAFÍA COMPUTADA DE TÓRAX

HALLAZGOS:
Árbol traqueo-bronquial principal permeable. Algunos quistes enfisematosos. Parénquima pulmonar sin imágenes de condensación ni nódulos sospechosos. Superficie pleural y pericardio sin alteraciones. Corazón de tamaño conservado. Grandes vasos mediastínicos de trayecto y calibre normal. Mayor cantidad de tejido tímico en mediastino anterior que lo habitual para la edad de la paciente, heterogéneo, no masiforme. Linfonodos mediastínicos de tamaño conservado. No se observan lesiones óseas traumáticas ni destructivas.

IMPRESIÓN:
Engrosamiento del mediastino anterior compatible una hiperplasia del timo. Quistes enfisematosos inespecíficos.